TC de tórax
Hallazgos: Han aumentado en número y tamaño los focos de vidrio esmerilado de los lóbulos superiores y , en menor medida, en el lóbulo medio, son de distribución peribroncovascular y periférica y se asocian a leve engrosamiento septal y leve dilatación bronquiolar. Atelectasia parcial de los lóbulos inferiores, algo mayor a derecha. Leve derrame pleural bilateral, mayor que en examen previo. No se observa neumotórax. Catéter yugular derecho con extremo distal en vena cava superior. Corazón y vasos del mediastino sin cambios. Leve derrame pericárdico. Linfonodos paracardíacos derechos de hasta 7 mm. Sonda enteral avanzada a abdomen.
Impresión diagnóstica: Focos de vidrio esmerilado en lóbulos superiores, que pueden ser de origen inflamatorio. Otra posibilidad diagnóstica es una neumonía organizada. Leve derrame pleural bilateral algo mayor que en examen previo. Leve derrame pericárdico.